Hallazgos: Árbol tráqueo-bronquial principal permeable. Grandes vasos mediastínicos de trayecto y calibre normal. Foco de atenuación en vidrio esmerilado en el segmento lingular inferior. Opacidad nodular en vidrio esmerilado de 9 mm de diámetro en el lobulo medio. No se observa derrame pleural. No se observa linfonodos mediastínicos aumentados de tamaño. Corazón de tamaño normal. Linfonodos axilares aumentados de tamaño.
Impresión diagnóstica: Las opacidades pulmonares posiblemente corresponden a focos infecciosos en evolución.